Informe de TC de tórax

Hallazgos:
Tráqueo y bronquios permeables de calibre normal. Signos de pleurodesis derecha. Ha disminuido el derrame pleural derecho con leve loculación al comparar con estudio anterior. Hay burbujas de gas en su espesor y opacidades lineales densas en las regiones basales. El parénquima pulmonar adyacente muestra engrosamiento de septos interlobulillares y opacidades en vidrio esmerilado en lóbulo superior, medio e inferior de predominio central asociado a engrosamiento bronquial. Condensación basal posterior derecha. Leve derrame pleural izquierdo, asociado a condensación atelectásica en el lóbulo inferior izquierdo. Corazón de tamaño normal. Leve derrame pericárdico. Prótesis valvular aórtica. Linfonodos mediastínicos de tamaño normal. Moderado enfisema subcutáneo derecho. Osteopenia difusa, concordante con el diagnóstico de referencia.

Impresión:
Pleurodesis derecha. Disminución de derrame pleural. Leve neumotórax derecho en el espesor del derrame. Las opacidades pulmonares visualizadas en el pulmón derecho pueden corresponder a edema. No se puede descartar un compromiso infeccioso. Derrame pleural izquierdo y condensación atelectásica en el lóbulo inferior izquierdo. Moderado enfisema subcutáneo.